Descripción de hallazgos: Cambios cicatriciales en el LSD sin cambios. Numerosos nódulos pulmonares bilaterales de distintos tamaños, sin cambios al comparar con estudio previo. El mayor de ellos ubicado el LID (imagen 87), mide 10 mm. Superficies pleurales normales, sin derrame. Enfisema pulmonar sin variaciones. Grandes vasos del mediastino y corazón sin variaciones. Persisten adenopatías mediastínicas, hiliares y cervicales, sin cambios en morfología o tamaño. No se observan lesiones óseas.
Impresión diagnóstica: Nódulos pulmonares sin cambios al comparar con estudio previo. Adenopatías mediastínicas e hiliares también sin variaciones.